TC DE TÓRAX
DESCRIPCIÓN DE HALLAZGOS: Árbol traqueo-bronquial principal permeable. Pulmones adecuadamente insuflados, sin imágenes de condensación ni nódulos. Pequeña banda atelectásica subsegmentaria lingular inferior. Superficies pleurales y pericardio sin alteraciones. Corazón de tamaño normal. Grandes vasos mediastínicos de trayecto y calibre normales. Calcificaciones en arterias coronarias. No se observan linfonodos mediastínicos aumentados de tamaño. Pequeño linfonodo hiliar izquierdo calcificado. Esqueleto torácico sin lesiones.
IMPRESIÓN DIAGNÓSTICA: Ateromatosis arterias coronarias. Resto del examen sin hallazgos patológicos.